HALLAZGOS:
Se obtuvo adecuada representación del tronco y las ramas de la arteria pulmonar. El tronco de la arteria pulmonar de calibre normal. No observo defectos de llene a nivel segmentario. No observo derrame pleural. Corazón de tamaño normal. No observo alteraciones pericárdicas. Aorta torácica de características normales. Parénquima pulmonar de densidad tomográfica conservada sin evidencias de compromiso intersticial ni focos de condensación.

IMPRESIÓN:
Sin evidencias de tromboembolismo pulmonar actual.